Tomografía computada de tórax
Descripción de hallazgos: Tráquea y bronquios principales permeables. Campos pulmonares bien expandidos. No hay condensaciones. Se identifica nódulo pulmonar a nivel de segmento anterior del lóbulo superior derecho de 3 mm, otro a nivel del segmento basal anterior del lóbulo inferior derecho de 2.5 mm segmento apical del lóbulo inferior derecho. Dos más densos de 3 mm en el lóbulo medio. Uno en el segmento límite entre el lóbulo superior Izquierdo y la língula de 2 mm. Otro de 3.5 mm en el segmento basal medial del lóbulo inferior izquierdo. Corazón de tamaño normal. No hay adenopatías mediastínicas. No hay derrame pleural ni pericárdico. Se identifica una trombosis de la vena yugular derecha a nivel de su extremo más caudal.
Impresión: Trombosis de vena yugular derecha. Nódulos pulmonares bilaterales de aspecto no específico, algunos de ellos hipodensos pudiera corresponder a implantes secundarios.